Informe de TC de tórax

Descripción de hallazgos:
Árbol traqueo-bronquial principal permeable. Dos nodulillos calcificados de 2 mm en el lóbulo superior derecho, benignos. No se observa imágenes de condensación ni nódulos mayores de 4 mm. Atelectasias subsegmentarias bibasales. Superficies pleurales y pericardio sin alteraciones. Corazón de tamaño normal. Grandes vasos mediastínicos de trayecto y calibre normales, permeables. No se observa linfonodos mediastínicos aumentados de tamaño. Esqueleto torácico sin lesiones traumáticas ni infiltrativas evidentes.

Impresión:
Examen sin evidencia de diseminación de primario conocido.